TC de tórax

Hallazgos:
Árbol tráqueo-bronquial principal permeable. Grandes vasos mediastínicos de trayecto y calibre normal. Arteria pulmonar mide 30 mm. Atelectasia del segmento anteromedial izquierdo. Nódulos de menos de 5 mm, de naturaleza indeterminada en segmentos basal lateral y posterior derecho, apicoposterior izquierdo, lingular superior y basal lateral izquierdo. Nódulo pulmonar, calcificado basal anteromedial izquierdo de 8 mm de aspecto secuelar. Patrón de engrosamiento septal bilateral en las regiones superiores y basales de ambos pulmones con leve engrosamiento bronquial Superficies pleurales normales Linfonodos mediastínicos sin alteraciones. Corazón de tamaño normal. Osteopenia.

Impresión:
Sin hallazgos de enfermedad linfoproliferativa. Engrosamiento de septos interlobulillares sugerente de edema pulmonar intersticial. Pequeños nódulos pulmonares de naturaleza indeterminada.